TC de tórax
Hallazgos: Se compara con examen de septiembre del 2010. Nódulo de 4 mm en el segmento basal anteromedial del lobulo inferior izquierdo, sin cambios. Los restantes nódulos pulmonares han desaparecido. No han aparecido nuevos nódulos. Superficies pleurales normales. Grandes vasos de configuración y calibre conservado. Ateromatosis aórtica. Linea venosa en vena cava superior. Corazón de tamaño normal. No se observa linfonodos hiliares o mediastínicos aumentados de tamaño.